Informe de TC de tórax

Hallazgos:
Traquea y bronquios principales de calibre conservado y permeables Aorta y vasos supraaortico de calibre normal Corazón de tamaño normal Parénquima pulmonar de adecuada transparencia, sin evidencias de condensaciones No se observa derrame pleural ni neumotórax En ventana ósea no se identifican rasgos de fractura

Impresión:
Examen sin hallazgos de significado patologico